TC de tórax
Hallazgos: Examen técnicamente adecuado, con buena opacificación de la arteria pulmonar y sus ramas. No se observan defectos de llene en el árbol arterial pulmonar compatibles con trombos. Tronco de la arteria pulmonar de 21 mm de diámetro. Cámaras cardiacas de tamaño conservado, con relación VD/VI < 1. Aorta de calibre normal, permeable, sin imágenes parietales hiperdensas ni flap de disección. No se observa dilatación de arterias bronquiales. No se observan linfonodos mediastínicos aumentados de tamaño. Superficies pleurales y pericardio sin alteraciones. Árbol traqueo-bronquial principal permeable. Pulmones sin imágenes de condensación ni nódulos. En segmentos apical y posterior del lóbulo superior derecho se observan algunos focos pseudonodulares en vidrio esmerilado, el mayor de ellos de 13 mm. Esqueleto torácico sin lesiones traumáticas ni infiltrativas evidentes. Alteración de la morfología del cuerpo vertebral T10, con menor altura de su muro posterior, inespecífico.
Impresión: AngioTC de tórax sin hallazgos patológicos. Pequeños focos en vidrio esmerilado en lóbulo superior derecho, pueden ser de origen inflamatorio o corresponder a focos de hemorragia alveolar.